Informe de TC de tórax

Hallazgos:
Árbol tráqueo-bronquial principal permeable. Grandes vasos mediastínicos de trayecto y calibre normal. Tres nódulos en el lobulo superior derecho, el mayor de 3 mm de diámetro. Nódulo de 2 mm de diámetro en el segmento basal anteromedial del lobulo inferior izquierdo. Nódulo de 2 mm de diámetro en el segmento basal lateral del lobulo inferior izquierdo. No se observa derrame pleural. No se observa linfonodos mediastínicos aumentados de tamaño. Corazón de tamaño normal.

Impresión diagnóstica:
Pequeños nódulos pulmonares de naturaleza indeterminada.